Informe de TC de tórax

Hallazgos:
Traquea y bronquios principales permeables. Pequeños nódulos pulmonares en la língula de 3 y 5 mm de diámetro, sin cambios (imagen 93 y 110). No se observa linfonodos mediastínicos aumentados de tamaño. Vena cava izquierda persistente como variante anatómica. Aorta y arteria pulmonar de trayecto y calibre normales.

Impresión:
Pequeños nodulos pulmonares de naturaleza indeterminada, estables en tamaño.